Tomografía computada de tórax

Hallazgos:
Arteria pulmonar adecuadamente contrastada de calibre normal, no se observan defectos de llene sugerentes de tromboembolismo pulmonar. Aorta de calibre conservado, con algunas placas de ateroma en su pared. Corazón de tamaño normal, con relación de VD - VI menor a 1. Tráquea y bronquios principales permeables. No se observan adenopatías mediastínicas ni hiliares. Esófago de calibre normal, distendido con contenido líquido. Focos de condensación segmentarios en ambas bases, mayores a derecha Nódulo de 3 mm en el segmento lateral del lóbulo medio derecho. Tenues áreas en vidrio esmerilado parcheado en lóbulo medio derecho. Leve enfisema paraseptal en el lóbulo superior izquierdo. No observo derrame pleural.

Impresión diagnóstica:
Examen negativo para tromboembolismo pulmonar. Condensaciones bibasales, mayores a derecha. Pequeño nódulo derecho de naturaleza indeterminada.